Informe de TC de tórax
Hallazgos: Árbol tráqueo bronquial principal permeable. Atelectasias subsegmentarias en ambos lóbulos inferiores, y língula. Leve dilatación bronquiectásica en segmentos basales de lóbulo inferior izquierdo. Grandes vasos mediastínicos de calibre y trayecto normal. No se identifica derrame pleural ni nódulos pulmonares sospechosos. Corazón de tamaño normal. No se identifican adenopatías mediastínicas. Esqueleto torácico sin lesiones traumáticas ni destructivas. Fenómenos degenerativos vertebrales dorsales. Placas de ateromas calcificadas en aorta.
Impresión diagnóstica: Ateromatosis aórtica. Atelectasias bibasales, leve bronquiectasia según lo descrito. Fenómenos degenerativos discovertebrales dorsales.